TC de tórax

Hallazgos:
Se cuenta con examen previo de abril 2009 para comparar. Persiste leve dilatación ectásica de la Aorta ascendente. Aneurisma disecante de la aorta descendente con extensión caudal a abdomen, reparada con endoprótesis endovascular, con anclaje proximal distal al origen de la arteria subclavia izquierda, y extremo distal aproximadamente a 13 cm de la emergencia del tronco celíaco. Inmediatamente caudal al extremo distal de la prótesis, se observa amplia comunicación del lumen verdadero con el falso, observándose aumento del flujo en este último, con casi completa desaparición del trombo mural que antes lo ocupaba. Secundario a esto se aprecia flujo retrogrado periprotésico y disminución de calibre del lumen verdadero Arteria pulmonar de calibre normal, permeable Tráquea y bronquios fuentes de trayecto y calibre normal, permeables. No se identifican adenopatías mediastínicas, hiliares ni axilares. Volúmenes pulmonares conservados. En segmentos dependientes de ambas bases pulmonares, se observan discretas áreas de reticulación de localización subpleural, asociado a pequeñas formaciones quísticas aisladas, no mayores de 6 mm., hallazgos esperables propios de la edad del paciente. Pequeño nódulo de naturaleza indeterminada en segmento anterior del lóbulo medio, sin cambios respecto del estudio previo . No hay signos de derrame pleural ni neumotórax.

Impresión diagnóstica:
Endoleak tipo I b. Aumento del flujo en lumen falso y repermeabilización de éste. Nódulo pulmonar de naturaleza indeterminada en lóbulo medio, sin cambios respecto de estudio previo.